Tomografía computada de tórax
Hallazgos: Árbol traqueo-bronquial principal permeable. Se observan algunas atelectasias subsegmentarias bibasales, no se identifican imágenes de condensación ni nódulos. Superficies pleurales y pericardio sin alteraciones. Corazón de tamaño normal. Grandes vasos mediastínicos de trayecto y calibre normales, Ateromatosis aórtica parcialmente calcificada. No se observan otros linfonodos mediastínicos aumentados de tamaño. Adenopatía paratraqueal inferior izquierda, heterogénea con el uso del contraste, mide 13x 14 x 10 mm. Esqueleto torácico sin lesiones traumáticas ni infiltrativas evidentes.
Impresión diagnóstica: Adenopatía paratraqueal izquierda.